Descripción de hallazgos:
Aorta torácica de calibre y trayecto conservados en todos sus segmentos. Con múltiples placas ateromatosas, algunas de ellas hipodensas y otras parcialmente calcificadas, marginales, principalmente en la cara lateral derecha y posterior de la aorta ascendente y arco aórtico. Úlcera de la aorta descendente en su tercio distal de aproximadamente 4 mm de profundidad y 15 mm de extensión longitudinal, que se encuentra a aproximadamente 56 mm del diafragma, sin cambios atenuación del tejido periaórtico adyacentes. Medidas de la aorta: Segmento Medida (mm) Anillo valvular aórtico 26 mm Porción sinusal 32 mm Unión sino-tubular 25 mm Aorta ascendente proximal 41 mm Aorta ascendente distal 39 mm Arco aórtico transverso 30 mm Arco aórtico distal 27 mm Istmo 29 mm Aorta descendente 36 mm Aorta infradiafragmática 31 mm Aorta a la altura del tronco celíaco 50 mm Aorta a la altura de la arteria mesentérica superior 21 mm Aorta a la altura de las arterias renales 22 mm Aorta infrarrenal 22 mm Ateromatosis parcialmente calcificada de los vasos supraaórticos y arterias coronarias. Pequeño trombo de aproximadamente 2 mm en el origen de tronco braquiocefálico, marginal. Tronco de la arteria pulmonar de 27 mm de diámetro. Corazón de tamaño normal. Adenopatía calcificada de 6 mm subcarinal. Resto de linfonodos mediastínicos de tamaño normal. Superficies pleurales y pericardio sin alteraciones. Árbol traqueo-bronquial principal permeable. Algunas secreciones mucosas del bronquio fuente izquierdo Pulmones hipoinsuflados, sin imágenes de condensación ni nódulos. Fenómenos hipoventilatorios y atelectasias subsegmentarias bibasales mayores a la izquierda. Cambios degenerativos cervico dorsales. Nódulo del lóbulo tiroideo derecho hipodenso, de 8 mm, de naturaleza indeterminada.

Impresión:
Pequeña úlcera de la aorta torácica descendente, sin signos de complicación aguda.. Leve dilatación aneurismática de la aorta ascendente. Pequeño trombo en el origen del tronco braquiocefálico. Adenopatía calcificada subcarinal, inespecífica. Lóbulo tiroideo derecho de naturaleza indeterminada. Se sugiere complementar estudio con ecografía tiroídea.